TC DE TÓRAX
DESCRIPCIÓN DE HALLAZGOS: Vía aérea principal permeable. No se observan focos de condensación. Nódulo de 3 mm en el segmento anterior del lóbulo superior derecho (imagen 59). No se observa derrame ni engrosamientos pleurales. Corazón de tamaño normal. Grandes vasos del mediastino de calibre normal. No se observan adenopatías hiliares o mediastínicas. Esqueleto torácico sin lesiones destructiva.
IMPRESIÓN DIAGNÓSTICA: Pequeño nódulo del lóbulo superior derecho sin cambios